TC de tórax

Hallazgos:
Se logra adecuado nivel de contraste de arteria pulmonar y sus ramas segmentarias. No se identifican defectos de llene endoluminales compatibles con trombos. Arteria pulmonar de calibre conservado, mide hasta 29 mm de diámetro máximo. La relación ventrículo derecho-ventrículo izquierdo menor a 1. Aorta torácica y troncos arteriales supraaórticos permeables de calibre conservado. Placa de ateroma cálcico en aorta ascendente, descendente torácica y arterias coronarias. Árbol traqueo bronquial principal de calibre conservado permeable. Pulmones hipoinsuflados, con bandas atelectásicas mayores en las bases. Disminución de volumen del lóbulo superior izquierdo con imagen de ocupación del espacio aéreo de aspecto cicatricial No se identifica derrama pleural ni neumotórax. No se identifican linfonodos mediastínicos mayor a 10 mm.

Impresión:
Examen negativo para tromboembolismo pulmonar actual.